Hallazgos: Árbol traqueo-bronquial principal permeable. Persiste patrón reticular fino intralobulillar, de predominio subpleural, dorsal y con gradiente apico basal, sin variaciones significativas. No se observa panalización. Bandas densas bibasales sin cambios respecto a examen previo. No se observa focos de condensación ni nódulos sospechosos. Superficies pleurales y pericardio sin alteraciones. Corazón de tamaño normal. Grandes vasos mediastínicos de trayecto y calibre normales. El tronco de la arteria pulmonar mide 27 mm, la raíz de la aorta mide 37 mm. Ateromatosis calcificada de vasos supraaorticos. No se observan lesiones óseas destructivas. Tiroides heterogénea, con presencia de calcificación de 2 mm en el lóbulo derecho. Reservorio de quimioterapia en región pectoral izquierda, con su extremo distal en vena cava superior.
Impresión diagnóstica: Enfermedad pulmonar intersticial sin cambios respecto a examen previo. Ateromatosis calcificada de vasos supraaórticos